Informe de TC de tórax

Hallazgos:
Examen técnicamente adecuado, con buena opacificación de la arteria pulmonar y sus principales ramas. Defecto de llene de aspecto agudo en la rama para el segmento del lóbulo medio, sin paso de medio de contraste hacia distal, compatible con trombo. Tronco de la arteria pulmonar de 24 mm de diámetro. Cámaras cardiacas de tamaño conservado, con relación VD/VI menor a 1. Superficie pericárdica sin alteraciones. Grandes vasos mediastínicos de calibre conservados. Como variante anatómica presenta un arco aórtico bovino. Placas de ateroma mixtas en aorta descendente. Adenopatías paraaórticas de hasta 12 mm e hiliar izquierda de 15 mm. No se observa derrame pleural. Árbol traqueo-bronquial principal permeable. Extensas opacidades en vidrio esmerilado predominantemente periféricas, que compromete todos lóbulos pulmonares y mayor hacia los lóbulos inferiores, con algunos focos de condensación. Leve enfisema centrolobulillar y paraseptal. Tornillo de fijación en la cabeza humeral izquierda. En el resto del esqueleto torácico no se observan lesiones óseas destructivas.

Impresión:
Tromboembolismo pulmonar agudo, sin signos de sobrecarga ventricular. Neumopatía multifocal altamente sospechosa de neumonia por COVID 19. Enfisema centrolobulillar y paraseptal. Adenopatías mediastínicas e hiliar izquierda según lo descrito. Placas de ateroma aórticas.